Hallazgos:
Arbol tráqueo bronquial principal permeable. No hay focos de condensación. Nódulo de 3 mm. para-cisural derecho calcificado Atelectasias subsegmentarias en segmentos basales posteriores. No hay derrame pleural. Las superficies pleurales y pericárdicas sin alteraciones. Corazón de tamaño normal. Grandes vasos mediastínicos de tamaño y trayecto conservado. Aorta ascendente mide 30 mm., descendente 26 y tronco arteria pulmonar 24. Linfonodos mediastínicos no aumentados de tamaño. Imagen hipodensa de 8 mm. en lóbulo tiroídeo derecho. Esqueleto óseo sin lesiones destructivas o escleróticas sospechosas.

Impresión:
Sin hallazgos sugerentes de diseminación secundaria en el tórax. Nódulo tiroídeo derecho.